Tomografía computada de tórax
Hallazgos: Tráquea y bronquios fuentes permeables. Bronquiectasias cilíndricas en lóbulo superior izquierdo. Ha aparecido un área de vidrio esmerilado periférica en el segmento anterior del lóbulo superior izquierdo, con mínima dilatación bronquiolar, otra área similar más pequeña en el segmento anterior del lóbulo superior derecho. Banda atelectásica del segmento lingular inferior, sin cambios. Pequeños nódulos calcificados bilaterales, benignos. Derrame pleural bilateral, no loculado, leve a derecha y moderado a izquierda. No se observa condensación ni neumotórax. Corazón de tamaño normal. Sin derrame pericárdico. Aorta de calibre y tamaño normal. Pequeñas placas de ateromatosis calcificadas en aorta. Tronco de la arteria pulmonar de calibre conservado, mide 22 mm. No se observan linfonodos mediastínicos mayores de 10 mm. Esqueleto torácico sin lesiones óseas destructivas. Espondilosis de columna dorsal. Mínimo enfisema en tejido subcutáneo a nivel del arco anterior de la 7ma costilla derecha.
Impresión: Áreas en vidrio esmerilado en lóbulos superiores, que pueden ser de origen inflamatorio. Derrame pleural bilateral. Mínima ateromatosis aórtica.